Informe de TC de tórax

Hallazgos:
Árbol tráqueo-bronquial principal permeable. Grandes vasos mediastínicos de trayecto y calibre normal. Persiste aumento de calibre de la arteria bronquial derecha, que nace de la cara derecha del arco áortico. Enfisema pulmonar centrolobulillar y paraseptal bilateral con bulas apicales, sin cambios significativos. Linfonodos mediastínicos sin variación. La masa del lóbulo superior derecho actualmente mide 3,0 x 1,4 cm. con un nódulo satélite de 1,7 x 1cm, sin variación significativa. La segunda masa ubicada en el segmento anterior del lóbulo superior derecho, de similares características que en examen previo, actualmente mide 4,1 x 2,3 cm, sin variación significativa. Los nódulos parcialmente calcificados ubicados en los segmentos del pulmón izquierdo, no presentan variación significativa: 8.09.2011 (mm.) 11.10.2011 (mm.) 27.12.2011 (mm.) Língula 10 21 22 Medial basal derecho 9 14 15 Medial basal izquierdo 9 x 6 12 x 19 12 Basal posterior izquierdo 4 11 10

Impresión diagnóstica:
Control neoplasia pulmonar, sin variación significativa respecto a examen previo.